Informe de TC de tórax

Descripción de hallazgos:
Se obtuvo una representación adecuada del tronco y las ramas de la arteria pulmonar mediante la inyección de contraste endovenoso. El tronco de la arteria pulmonar tiene un calibre transverso de 2,5 cm y es menor que la aorta ascendente. Adecuada permeabilidad tanto del tronco como de las ramas, sin observar engrosamientos parietales ni otras alteraciones de su lumen. Ateromatosis aórtica. Se observa calcificación en el plano valvular aórtico. Las arterias bronquiales son de calibre normal. En el parénquima pulmonar no se observa atenuación en mosaico. Se observa algunos nódulos a nivel del segmento anterior del lóbulo superior derecho, correspondientes a dos nódulos de 5 mm cada uno o hasta pequeñas bronquiectasias aisladas periféricas a nivel de la língula. Derrame pleural derecho de leve cuantía sin evidente realce de las hojas pleurales. Se observa adenopatías mediastínicas para traqueales superiores, inferiores de hasta 10 mm de diámetro menor. Corazón aumentado de tamaño a expensas de cavidades derechas, ventrículo derecho se encuentra dilatado hasta un diámetro transverso de 7 cm y la aurícula derecha presenta dilatación severa, con un diámetro transverso de 11 cm y longitudinal de 8 cm, hay dilatación severa del anillo valvular tricuspideo que alcanza a 5,4 cm. No observo engrosamiento ni calcificaciones en el pericardio. No observo derrame pericárdico. Los cortes incluyen en el hemi abdomen superior muestran ascitis peri hepática y peri esplénica.

Impresión:
Examen sin evidencias de trombo embolismo pulmonar. No observo dilatación de las arterias pulmonares. Derrame pleural derecho de leve cuantía. Ascitis leve. Dilatación significativa de las cavidades cardiacas derechas. Ateromatosis aórtica. Signos de esclerosis valvular aórtica.